Informe de TC de tórax
Hallazgos: Vía aérea permeable. Corazón de configuración normal. Leve derrame pericárdico. Calcificaciones coronarias y en el plano de la válvula aórtica. Linfonodos mediastínicos menores de 10 mm de diámetro menor. Aumento de calibre de la arteria pulmonar de 32 mm. Dilatación del esófago torácico que demuestra sonda enteral en su espesor. Residuos pleurales apicales bilaterales. Engrosamiento de paredes bronquiales predominantemente en bases pulmonares asociado a algunas imágenes nodulillares centrolobulillares y árbol en brote, más acentuado en el lóbulo inferior izquierdo. No se observa derrame pleural ni neumotórax. Compromiso degenerativo de la columna dorsal.
Impresión: Engrosamiento de paredes bronquiales asociado a nodulillos centrolobulillares y árbol en brote de probable etiología inflamatoria infecciosa. Calcificaciones coronarias y aórticas. Leve derrame pericárdico. Aumento de calibre del la arteria pulmonar sugerente de hipertensión pulmonar. Ateromatosis cálcica de la aorta. Dilatación del esófago torácico.